Informe de TC de tórax
Hallazgos: Árbol tráqueo-bronquial principal permeable. No se observa imágenes de condensación. Nódulo sólido poligonal de 4 mm en segmento anterior del lóbulo superior derecho, con aspecto de linfonodo, sin cambios. Bandas atelectásicas bibasales. Leve enfisema centrilobulillar y paraseptal. No se observa derrame pleural. Pericardio sin alteraciones. Corazón de tamaño normal. Grandes vasos mediastínicos de trayecto y calibre normal. Ateromatosis aórtica. No se observa linfonodos mediastínicos aumentados de tamaño. Cambios degenerativos en columna dorsal. Sin lesiones óseas de carácter destructivo.
Impresión: Leve enfisema pulmonar. Bandas atelectásicas bibasales. Ateromatosis aórtica.